Hallazgos: Vía aérea principal permeable. Dos nódulos sólidos de 3 mm del segmento lateral del lóbulo medio (Serie 2, Imágenes 151 y 154) Pequeños granulomas calcificados. Placa calcificada de la pleural parietal izquierda asociada a tenue panalización. No se observa derrame pleural ni neumotórax. Corazón de tamaño normal. Calcificación del anillo de la válvula mitral. No se observa derrame pericárdico. Grandes vasos mediastínicos de trayecto y calibre normal. Placas de ateroma calcificadas del arco aórtico y aorta descendente. Origen común de la arteria carótida común izquierda y del tronco braquiocefálico, como variante anatómica. No se observan linfonodos aumentados de tamaño. Esqueleto torácico sin lesiones traumáticas ni destructivas. Cambios degenerativos de la columna dorsal.
Impresión: Pequeños nódulos pulmonares derechos inespecíficos. Placa pleural aislada en el hemitórax izquierdo. Ateromatosis aórtica.